TC de tórax
Antecedentes: Carcinoide operado.
Hallazgos: Tráquea y bronquios principales permeables. Signos de segmentectomía del lóbulo inferior izquierdo. No se observan focos de condensación o nódulos. Banda cicatricial en lóbulo superior izquierdo asociado a dilatación bronquial focal. No se observa derrame pleural. Aorta torácica y arteria pulmonar del de calibre conservado. Placa de calcio en la pared aórtica. Corazón de tamaño normal. No se observan adenopatías hiliares o mediastínicas. Linfonodos cervicales inferiores y axilares normales. Estructura ósea sin lesiones destructivas o infiltrativas. Pequeño nódulo tiroideo izquierdo de 5 mm.
Impresión: Examen sin hallazgos sugerentes de recidiva.